Tomografía computada de tórax
Hallazgos: Examen técnicamente adecuado, con buena opacificación de la arteria pulmonar y sus ramas. No se observa defectos de llene en el árbol arterial pulmonar compatibles con trombos. Tronco de la arteria pulmonar aumentado de calibre, mide 32 mm de diámetro. Adelgazamiento parietal y dilatación de la región apical del VI. Relación VD/VI menor de 1. Calcificaciones coronarias extensas. Calcificación del anillo mitral. Mínimo derrame pericárdico. Resto de grandes vasos mediastínicos de calibre y trayecto normales. Ateromatosis calcificada aórtica. Leve derrame pleural a izquierda y moderado a derecha. Árbol traqueo-bronquial principal permeable. Engrosamiento septal y del intersticio axial liso bilateral. No se observa imágenes de condensación. Nódulos sólidos de hasta 5 mm en el segmento posterior del lóbulo superior derecho (Imagen 126), anterior del lóbulo superior derecho (142) y segmento lateral del lóbulo medio (Imagen 171). Otro nódulo sólido de 11 mm en el segmento superior del lóbulo inferior derecho (Imagen 201). Nódulo sólido subpleural de 9 mm apicoposterior del lóbulo superior izquierdo (Imagen 65). Linfonodos mediastínicos levemente aumentados de tamaño. Esqueleto torácico sin lesiones traumáticas ni infiltrativas evidentes. Nódulos tiroideos bilaterales hipodensos, a derecha uno parcialmente calcificado.
Impresión: Examen sin evidencias de tromboembolismo pulmonar. Aumento de calibre del tronco de la arteria pulmonar. Hallazgos compatibles con edema pulmonar. Cardiomegalia y secuela de aspecto isquémico apical en VI. Nódulos pulmonares bilaterales de naturaleza indeterminada. Derrame pleural bilateral. Ateromatosis aórtica y coronaria. Nódulos tiroideos.